Descripción de hallazgos:
Pulmones hipoinsuflados. Nódulo de 3,6 mm. de diámetro en el segmento anterior del lóbulo superior derecho. Nódulo de 2 mm. de diámetro en el segmento anterior del lóbulo superior derecho. El árbol traqueo bronquial principal se observa permeable. No se observa linfonodos mediastínicos aumentados de tamaño. Cámaras cardíacas discretamente aumentadas de tamaño. No se observa derrame pleural.

Impresión diagnóstica:
Pequeños nódulos pulmonares de naturaleza indeterminada en el segmento mencionado.